TC de tórax
Hallazgos: Vía aérea principal permeable. No se observan focos de condensación en el parénquima pulmonar. Algunos pequeños nódulos pulmonares sospechosos No se observa derrame pleural ni neumotórax. Superficies pleurales sin alteraciones. Corazón de tamaño normal. Trayecto de grandes vasos mediastínicos sin alteraciones, y son de calibre normales. No se observa derrame pericárdico. Linfonodos paraespinales izquierdos y paraesofágicos levemente aumentados de tamaño. Linfonodos supraclaviculares de hasta 10 mm. Masa axilar izquierda sugerente de adenopatía de 52 x 45 mm. No se observan alteraciones del esqueleto óseo.
Impresión: Masa axilar izquierda compatible con diagnóstico de referencia. Algunos linfonodos aumentados de tamaño supraclaviculares, paraespinales izquierdos y paraesofágicos.